Hallazgos:
Vía aérea principal permeable. No se observa focos de condensación ni nódulos pulmonares sospechosos. No se observa derrame pleural. Superficie pleural lisa. Grandes vasos mediastínicos de calibre normal. Calcificaciones parietales en aorta descendente. Corazón de tamaño normal. No se observa derrame pericárdico. Linfonodos mediastínicos entre tamaño normal. Esqueleto torácico sin lesiones de tipo infiltrativo.

Impresión diagnóstica:
Ateromatosis aórtica.